Hallazgos: Tráquea y bronquios principales permeables. Algunas secreciones móviles con la tos en ambos bronquios fuentes y bronquio intermediario. Pulmones adecuadamente insuflados. No se observan focos de condensación. Pequeña atelectasia bibasal y el lóbulo medio. Múltiples nódulos y opacidades nodulares pulmonares bilaterales, los mayores miden 8 mm. y se ubican en segmento basal posterior del lóbulo inferior derecho (imagen 128) y en língula (imagen 87). Corazón de tamaño normal. Pleuras y pericardio normales. Grandes vasos mediastínicos de calibre y trayecto conservado. Placas de ateroma calcificadas en aorta. Linfonodos mediastínicos e hiliares de tamaño normal. Esqueleto torácico sin lesiones infiltrativas ni traumáticas evidentes.
Impresión: Múltiples nódulos pulmonares bilaterales, de naturaleza indeterminada.